Tomografía computada de tórax

Hallazgos:
Examen técnicamente adecuado, con buena opacificación de la arteria pulmonar y sus ramas. Se visualiza tubo orotraqueal con su extremo distal en el bronquio fuente derecho, a 30 mm de la carina. Dudoso defecto de llene en bronquios subsegmentarios del segmento apical derecho y del segmento basal anterior derecho. Los arterias pulmonares izquierdas, son parcialmente evaluables, debido a atelectasia masiva del hemipulmon, en estas condiciones impresionan no existir defectos de llene en los segmentos evaluables. Tronco de la arteria pulmonar de 22 mm de diámetro. Cámaras cardiacas de tamaño conservado, con relación VD/VI < 1. Grandes vasos mediastínicos sin alteraciones. No se observan linfonodos mediastínicos aumentados de tamaño. Superficies pleurales y pericardio sin alteraciones. Pulmones parcialmente evaluables por artefacto de movimiento. Se observa atelectasia masiva del pulmón izquierdo, asociada a desplazamiento ipsilateral de las estructuras mediastinicas y a leve neumotórax. Pulmón derecho adecuadamente insuflado, con atelectasias subsegmentarias del lóbulo sueprior Vía venosa central ingresando por vena subclavia derecha y con su extremo distal en la vena cava superior. Esqueleto torácico sin lesiones.

Impresión:
Dudoso defecto de llene en bronquios subsegmentarios del segmento apical derecho y del segmento basal anterior derecho. Atelectasia masiva del pulmón izquierdo, asociada a leve neumotórax.